TC de tórax

Hallazgos:
Se obtuvo representación adecuada del territorio arterial pulmonar con la inyección de contraste endovenoso. El tronco de la arteria pulmonar es de calibre normal (2.9 cm.) y permeable al igual que las ramas intra-pulmonares hasta el nivel subsegmentario. En el parénquima pulmonar no hay imágenes sugerentes de infarto. Extensa impactación mucosa en bronquios de nivel segmentario en el lóbulo superior derecho. Enfisema pulmonar severo de distribución preferente centro lobulillar y predominio del lóbulo superior. No observo nódulos ni masas pulmonares. Aorta torácica de calibre normal, sin alteraciones parietales. Corazón levemente aumentado de tamaño en forma global. Derrame pericárdico laminar. Atelectasias bibasales. En la región subcarinal se observa un grupo de adenopatías lateralizadas a derecha, que mide aproximadamente 12-13 mm. Adenopatías paratraqueales superiores derechas de 12 mm., mal delimitadas.

Impresión:
Sin evidencias de tromboembolismo pulmonar actual. Adenopatías mediastínicas, mal delimitadas y que se sugiere controlar con tomografía computada. Impactación mucosa en bronquios de lóbulo inferior derecho. Atelectasias bibasales. Enfisema pulmonar severo.